Informe de TC de tórax
Hallazgos: Árbol tráqueo-bronquial principal permeable. Aorta de trayecto y calibre normal. Catéter subclavio izquierdo con su extremo distal en vena cava superior. Leve dilatación del tronco de la arteria pulmonar. Defectos de llene compatibles con trombos no oclusivos en ambas ramas principales y rama interlobar derecha. Se observa también imágenes de trombo en tronco anterior de la arteria pulmonar derecha y ramas segmentarias de ambos lóbulos superiores y rama segmentarla del lóbulo inferior izquierdo. Pulmones bien insuflados, sin imágenes de condensación. Dos pequeños nódulos pulmonares bilaterales sin variaciones con respecto a exámenes previos. Derrame pleural laminar a izquierda. No se observa linfonodos mediastínicos aumentados de tamaño. Cámaras cardiacas de tamaño normal. Relación VD/VI menor a 1.
Impresión diagnóstica: Tromboembolismo pulmonar, sin evidencias de sobrecarga del VD. Pequeños nódulos pulmonares de naturaleza indeterminada.